TC de tórax
Descripción de hallazgos: Árbol traqueobronquial principal permeable, con leve engrosamiento bronquial bilateral. Opacidad nodular de morfología poligonal en segmento superior del lóbulo inferior derecho (imagen 122) y otra adosada a la cisura en lóbulo medio (imagen 100), que pueden corresponder a linfonodos intrapulmonares y no presentan cambios con respecto a estudio previo. Superficies pleurales y pericardio sin alteraciones. Grandes vasos mediastínicos de calibre normal. Disminución de calibre de vena yugular interna izquierda sin cambios. Corazón de tamaño normal. Calcificaciones parietales en aorta, vasos supraaórticos y arterias coronarias. Pequeñas adenopatías en cadenas mamarias internas izquierdas y linfonodos paracardíacos derechos de hasta 5 mm, sin cambios. No observo otros linfonodos mediastínicos aumentados de tamaño. Diminución difusa de la densidad en el esqueleto torácico, en este contexto no se identifican lesiones óseas de aspecto agresivo. Lesión de estirpe lipomatosa en el músculo redondo menor derecho, sin cambios.
Impresión: No han aparecido nódulos pulmonares sospechosos. Pequeñas adenopatías en cadenas mamarias internas, sin cambios. Resto del estudio sin variaciones.